Descripción de hallazgos:
No se observan defectos de llene en el territorio vascular pulmonar. El tronco de la arteria pulmonar principal mide 27 mm. Corazón de tamaño normal. La relación ventrículo derecho / ventrículo izquierdo es menor de 1. La aorta ascendente mide 29 mm y la aorta descendente 24 mm. Tráquea y bronquios permeables y de calibre normal. Parénquima pulmonar de estructura conservada, sin nódulos ni focos de condensación. Superficies pleurales normales. Disminución difusa de la densidad del parénquima hepático, compatible con esteatosis.

Impresión:
Examen negativo para tromboembolismo pulmonar.